Informe de TC de tórax
Descripción de hallazgos: Prótesis tubular valvulada aórtica con anillo metálico y reemplazo hasta el nivel del arco. Mide aproximadamente 28 mm en anillo y 30mm en región tubular. Leve neumomediastino y aumento de densidad del tejido adiposo periaórtico como cambios postquirúrgicos esperables. También se identifica leve enfisema las partes blandas de la pared torácica anterior. Tráquea y bronquios principales permeables. Condensación de aspecto atelectásico en ambas bases pulmonares, mayor a izquierda donde se observa compromiso parcial del lóbulo inferior izquierdo. Leve derrame pleural bilateral de densidad líquida. Mínima cantidad de líquido pericárdico, con grosor de 4 mm No se identifica neumotórax. Restantes grandes vasos mediastínicos impresionan de calibre y trayecto conservados. Corazón aumentado de tamaño. No se identifican adenopatías mediastínicas. Suturas metálicas de esternotomía en línea media, continuos. Resto del estudio sin cambios.
Impresión: Cambios postquirúrgicos de reemplazo valvular aórtico. Leve derrame pleural bilateral, con condensación de aspecto atelectásico en ambas bases pulmonares. Mínimo derrame pericárdico.